HALLAZGOS:
Arbol tráqueo bronquial principal permeable. Parénquima pulmonar sin imágenes de condensación ni enfermedad intersticial. Bandas de aspecto cicatriciales en el lóbulo superior izquierdo y en el lóbulo inferior derecho, el cual se asocia a este nivel a un nódulo paracisural calcificado, que no presenta cambios respecto a examen previo. No se observan linfonodos mediastínicos aumentados de tamaño. Corazón de tamaño normal. Pericardio sin alteraciones. Grandes vasos mediastínicos de trayecto y calibre normales. Calcificaciones parietales de aorta y ramas coronarias. No se observa derrame pleural. Esqueleto torácico sin lesiones destructivas.

IMPRESIÓN:
Bandas cicatriciales en ambos pulmones, sin cambios respecto a examen previo. Ateromatosis aorto coronaria.